Descripción de hallazgos: Examen técnicamente adecuado, con buena opacificación de la arteria pulmonar y sus ramas. Pequeño defecto de llene central en rama subsegmentaria medial del lóbulo medio, compatible con trombo. Tronco de la arteria pulmonar de calibre normal, mide 28 mm de diámetro. Cámaras cardiacas de tamaño conservado, con relación VD/VI < 1. Restantes vasos mediastínicos sin alteraciones. No se observa linfonodos mediastínicos aumentados de tamaño. Derrame pleural leve bilateral, mayor a derecha. Atelectasia casi completa del lóbulo inferior derecho y parcial de lóbulo inferior izquierdo y lóbulo medio. Pulmones sin imágenes de condensación ni nódulos. Árbol traqueo-bronquial principal permeable. Esqueleto torácico sin lesiones infiltrativas. Disminución de altura cuerpos vertebrales dorsales medios. Leve cantidad de líquido libre peritoneal perihepático. Neumoperitoneo, contexto postquirúrgico.
Impresión: Tromboembolismo pulmonar subsegmentario derecho, sin signos de sobrecarga ventricular derecha. Atelectasias de lóbulos inferiores y lóbulo medio. Derrame pleural leve bilateral. Neumoperitoneo y leve ascitis.